TC de tórax
Antecedentes clínicos: Neoplasia de colon. Control.
Descripción de hallazgos: Tráquea y bronquios permeables. Cambios cicatriciales en el lóbulo superior izquierdo con dilatación bronquial, sin variaciones. Persiste el nódulo con atenuación en vidrio esmerilado apical derecho y nódulo de 2 mm en el lóbulo superior izquierdo, sin variaciones. No han aparecido nódulos sospechosos. Superficies pleurales sin engrosamientos o derrame. Vía venosa con extremo en vena cava superior. Aorta torácica y arteria pulmonar de calibre conservado. Corazón de tamaño normal. No se observan adenopatías hiliares o mediastínicas. Glándula tiroides aumentada de volumen y estructura heterogénea, particularmente en el lóbulo derecho. Estructura ósea sin lesiones destructivas o infiltrativas.
Impresión diagnóstica: Examen sin hallazgos sugerentes de diseminación en el tórax y sin cambios al comparar con estudio anterior.